TOMOGRAFÍA COMPUTADA DE TÓRAX
HALLAZGOS: Árbol traqueo bronquial principal permeable. Nódulos pulmonares menores de 4 mm segmento apical del lóbulo superior derecho (imagen 77), en la língula (imagen 132) y segmento superior del lóbulo inferior izquierdo (imagen 131), sin cambios respecto estudio previo. No han aparecido nuevos nódulos. Mínimo engrosamiento pleural posterior derecho, inespecíficos. Corazón de tamaño normal. No se observa derrame pericárdico. Calcificación de arterias coronarias. Grandes vasos mediastínicos de trayecto y calibre normales. Ateromatosis cálcica aórtica. No se observan linfonodos mediastínicos aumentados de tamaño. Adenopatía paracardíaca derecha miden 10 x 16 mm, sin cambios. Esqueleto torácico sin lesiones traumáticas ni destructivas. Reservorio de quimioterapia la región pectoral derecha con extremo distal en vena cava superior. Nódulos tiroideos bilaterales, sin cambios.
IMPRESIÓN DIAGNÓSTICA: Nódulos pulmonares bilaterales de naturaleza indeterminada, sin cambios. Adenopatía paracardíaca derecha sin cambios. Ateromatosis aorto-coronaria.